Informe de TC de tórax
Hallazgos: Árbol traqueo-bronquial principal permeable. No se observan imágenes de condensación. Se observa 3 nódulos sólidos, de entre 4 y 6 mm de diámetro, en el lóbulo inferior derecho (imágenes 174, 179 y 243). Dos nódulos adosados a la pleura en el lóbulo inferior izquierdo (imágenes 213 y 260) Múltiples nódulos calcificados bilaterales, de aspecto benigno. Enfisema pulmonar leve, de distribución centrolobulillar y paraseptal , y predominio en lóbulos superiores. No se observa derrame pleural ni pericardico. Corazón de tamaño normal. Grandes vasos mediastínicos de trayecto y calibre normales. Ateromatosis aortica leve. No se observan linfonodos mediastínicos aumentados de tamaño. Lesión ósea lítica del cuerpo vertebral de T8, que produce destrucción cortical y que se extiende a las partes blandas adyacentes y el canal medular. IMRESIÓN: Nódulos pulmonares de naturaleza indeterminada. Lesión lítica el cuerpo vertebral de T8, compatible con implante secundario. Enfisema pulmonar leve. Ateromatosis aortica leve.